TC DE TÓRAX
HALLAZGOS: Tráquea y bronquios fuentes permeables, de calibre conservado. En los segmentos basales de los lóbulos inferiores, mayor a izquierda y, en menor medida en la língula, se observa micronódulos calcificados, algunos agrupados, la mayoría sigue los trayectos de las arteriolas o los bronquiolos pulmonares y varios alcanzan la superficie pleural. No se observa nódulos de morfología sospechosa. Cambios posquirúrgicos pleuropulmonares en el lóbulo superior derecho y lóbulo medio. No se observa condensación, neumotórax ni derrame pleural. Múltiples linfonodos mediastínicos, ninguno de ellos mayor de 10 mm. Linfonodos calcificados subaórticos y subcarinales. Corazón de tamaño normal. Sin derrame pericárdico. Ateromatosis calcificada en aorta, vasos supraaórticos y coronarias. Leve dilatación sacular del arco aórtico. Arteria pulmonar mide 29 mm. Esqueleto torácico sin lesiones infiltrativas. Imagen esclerótica en 6° arco costal derecho, probable foco de enostosis. Secuela de fractura en 9° y 10° arco costal izquierdo. Discopatía degenerativa de columna dorsal. Lesión focal hepática hipodensa en el segmento V de aproximadamente 39 mm, con densidad espontánea mayor de 20 UH.
IMPRESIÓN: Microcalcificaciones pulmonares, inespecíficas. Ateromatosis aortocoronaria. Pequeño aneurisma sacular del arco aórtico. Lesión focal hepática, que se sugiere estudiar dirigidamente.